Hallazgos: Vía aérea principal permeable. No se observa foco de condensación. Areas de enfisema centrolobulillar y paraseptal en lóbulos superiores. Densidades lineales irregulares y bronquiectasias por tracción en lóbulos inferiores. Nódulo calcificado de 9 mm en el segmento apical del lóbulo superior derecho, benigno. Grandes vasos mediastínicos de trayecto y calibre conservados, con algunas placas de ateroma parietales aorticas parcialmente calcificadas. No se observa linfonodos mediastínicos aumentados de tamaño. Corazón de tamaño conservado. Calcificaciones en arterias coronarias.
Impresión: Examen sin evidencias de diseminación macroscópica de enfermedad de base. Imágenes de aspecto residual en lóbulos inferiores. Ateromatosis calcica de aorta y arterias coronarias.